Hallazgos:
Tráquea, bronquios principales permeables, escasas secreciones adosadas a la tráquea. Finas opacidades nodulares centrolobulillares en lóbulos superiores compatibles con bronquiolitis respiratoria. En el LII hay opacidad lineal de 3 mm (imagen 103). En este estudio no contrastado no se demostró adenopatías mediastínicas, el corazón y los grandes vasos son de calibre y trayecto normales. Pericardio, superficies pleurales sin alteraciones. No se demostró lesiones destructivas del esqueleto torácico, islote de compacta en el cuerpo vertebral T11.

Impresión:
Sin evidencia de diseminación torácica. Signos de bronquiolitis respiratoria.